Hallazgos: Tráquea y bronquios principales permeables, de calibre conservado. Parénquima pulmonar de estructura normal, sin focos de condensación ni nódulos. No se observa derrame pleural. Grandes vasos de trayecto y calibre conservado. Corazón de tamaño normal. Pericardio sin alteraciones. Linfonodos hiliares y mediastínicos sin alteraciones.
Impresión: Examen sin hallazgos sugerentes de diseminación secundario en el tórax.